TOMOGRAFÍA COMPUTADA DE TÓRAX
ANTECEDENTES: Nódulo pulmonar izquierdo visualizado en el último control. CA de colon etapa II. Se compara con tomografía de marzo de 2017.
DESCRIPCIÓN DE HALLAZGOS: Tráquea y bronquios permeables. No se observan focos de condensación. Se ha resuelto el nódulo del lóbulo inferior izquierdo. No se observa aparición de otros nódulos. No se observa derrame pleural. Aorta y arteria pulmonar de calibre conservado. Vía venosa en vena cava superior. Corazón de tamaño normal. No se observan adenopatías hiliares o mediastínicas. Linfonodos cervicales inferiores y axilares normales. Estructura ósea sin lesiones destructivas o infiltrativas.
IMPRESIÓN: Resolución del nódulo pulmonar izquierdo visualizado previamente. No se observan hallazgos sugerentes de diseminación en el tórax.